Informe de TC de tórax
Hallazgos: Traquea y bronquios principales permeables, de calibre normal. Signo de enfermedad pulmonar intersticial caracterizado por opacidades lineales irregulares de predominio cortical asociado a aumento de densidad en vidrio esmerilado y bronquiolectasias por tracción. No se observan nódulos mayores de 3 mm. ni focos de condensación. No se observa panalización. La aorta ascendente mide 46 mm. y la aorta descendente 31 mm. Tronco de la arteria pulmonar principal mide 34 mm. Arteriosclerosis aórtica y de arterias coronarias. Corazón aumentado de tamaño. Pericardio sin alteraciones. Linfonodos hiliares y mediastínicos normales. Quiste renal izquierdo con paredes parcialmente calcificadas de 87 mm.
Impresión diagnóstica: Signo de enfermedad pulmonar intersticial sin características de UIP. Podría corresponder a una NSIP. Aumento de calibre de la aorta ascendente. Arteriosclerosis aórtica y de arterias coronarias. Aumento de calibre del tronco en arteria pulmonar. Cardiomegalia. Quiste complejo renal izquierdo.